TC de tórax

Descripción de hallazgos:
Tráquea y bronquios permeables. Enfisema pulmonar centrolobulillar y paraseptal mayor en las regiones superiores. No se observan focos de condensación o nódulos mayores de 3 mm. No se observa derrame pleural. Aorta torácica y arteria pulmonar de calibre conservado. Placas de calcio en la pared aórtica y el territorio coronario izquierdo. Corazón de tamaño normal. Leve cantidad de líquido pericárdico. No se observan adenopatías hiliares o mediastínicas. Linfonodos cervicales inferiores y axilares normales. Estructura ósea sin lesiones destructivas o infiltrativas.

Impresión diagnóstica:
Enfisema pulmonar. Aterosclerosis aórtica y coronaria.